Informe de TC de tórax

Hallazgos:
Tubo traqueal con extremo distal en el bronquio fuente derecho. Atelectasia parcial del lóbulo inferior derecho y de segmentos basales del lóbulo inferior izquierdo, asociado a derrame pleural de cuantía moderada a derecha y leve a izquierda, levemente aumentado respecto de estudio previo. No han aparecido focos de condensación. Corazón con una relación VD/VI menor a 1. No se observa derrame pericárdico. Electrodos de marcapasos bicameral posicionados en orejuela derecha y pared septal del ápex ventricular derecho. Tronco de la arteria pulmonar de 25 mm de diámetro. Trombos en el territorio arterial pulmonar segmentario y subsegmentario bilateral, conocidos. Se han resuelto los trombos de la arteria pulmonar izquierda principal. Placas ateromatosas calcificadas en el arco aórtico. Se identifican dos catéteres venosos centrales, uno ingresando por la vena yugular derecha y el otro por la vena subclavia izquierda, todos con extremo distal en vena cava superior. No se observa linfonodos mediastínicos aumentados de tamaño. Sonda enteral que transcurre por el esófago hacia el estómago. Esqueleto torácico sin lesiones de aspecto agresivo. Hernia hiatal.

Impresión:
Tubo traqueal monobronquial derecho. Tromboembolismo pulmonar, conocido, según lo descrito. Moderado derrame pleural bilateral. Resto sin cambios.